Hallazgos:
Árbol tráqueo-bronquial principal permeable. Grandes vasos mediastínicos de trayecto y calibre normal. Pulmones bien insuflados, sin imágenes de condensación. Nódulo sólido de 4 mm en segmento superior del lóbulo inferior del pulmón izquierdo, sin cambios con respecto a examen previo. Tres nódulos subpleurales de hasta 4 mm, adosados, en los segmentos basal lateral del LII, basal posterior del LID y posterior del LSD, sin cambios. No se observa derrame pleural. No se observa linfonodos mediastínicos aumentados de tamaño. Corazón de tamaño normal.

Impresión diagnóstica:
Nódulos pulmonares de carácter indeterminado, sin cambios con respecto a examen previo.